TC de tórax

Hallazgos:
Árbol tráqueo bronquial principal permeable. No se observa focos de condensación. Atelectasias subsegmentarias bibasales. Dos nódulos calcificados menores de 4 mm. en los segmentos basales, benignos. Opacidad nodular con atenuación en vidrio esmerilado en el segmento lateral del lóbulo medio de 3 mm (imagen 123). Superficies pleurales y pericardio sin alteraciones. Corazón de tamaño normal. Grandes vasos mediastínicos de calibre y trayecto habituales. Ateromatosis cálcica aortica y de arterias coronarias. En el mediastino antero-inferior se identifica una masa de partes blandas de bordes lobulados y bien definidos de 44 x 23 mm en el eje axial, sin calcificaciones, homogénea sin uso de contraste, que contacta con la pared de la aorta ascendente, con fino plano de clivaje adiposo. También contacta con el pericardio. No hay evidentes signos de invasión. No se identifican linfonodos mediastínicos mayores de 10 mm. Esqueleto torácico sin lesiones traumáticas ni infiltrativas. Incidentalmente se aprecia un nódulo en la glándula suprarrenal derecha de 13 mm y 6 UH. En la suprarrenal izquierda hay otro nódulo de 6 mm y -15 UH.

Impresión diagnóstica:
Masa de mediastino anterior, que con mayor probabilidad corresponde a un timoma. Pequeña opacidad nodular en vidrio esmerilado en el lóbulo medio. Ateromatosis aorto-coronaria. Pequeños adenomas suprarrenales.